INFORME DE TC DE TÓRAX
HALLAZGOS: Tiroides aumentada de tamaño, con múltiples nódulos bilaterales. Tubo endotraqueal a 3 cm de la carina Sonda enteral avanzada hacia abdomen. Vía venosa central con su extremo distal insinuándose en vena cava superior. Árbol tráqueo-bronquial principal permeable, con calcificaciones en cartílagos traqueo - bronquiales. Grandes vasos mediastínicos de trayecto y calibre normal, con múltiples placas calcicas en aorta y vasos supra aorticos y arterias coronarias. Pulmones regularmente insuflados. Condensación de ambas bases pulmonares, asociado a leve derrame pleural izquierdo y laminar derecho. Bandas atelectásicas bibasales. Linfonodos mediastínicos menores de 10 mm. de diámetro menor. Corazón de tamaño normal.
IMPRESIÓN DIAGNÓSTICA: Condensación en ambas bases pulmonares, asociado a leve derrame pleural bilateral, compatible con diagnostico de referencia. Bocio multinodular.